TC DE TÓRAX

HALLAZGOS:
Examen técnicamente adecuado, con buena opacificación del tronco arteria pulmonar y sus ramas. En éstas condiciones se observa un defecto de llene central subsegmentaria apical del lóbulo superior derecho, que determina aumentado de calibre del vaso, de aspecto agudo. No se observan otros defectos de lleno sugerentes de trombos. Tronco de la arteria pulmonar de calibre normal, mide 25 mm. Resto los grandes vasos mediastínicos de trayecto y calibre normal. Corazón de tamaño normal. No se observa derrame pericárdico. No se observan adenopatías mediastínicas. Leve derrame pleural bilateral, mayor a derecha. Atelectasia subsegmentaria de los segmentos basales posteriores del lóbulo inferior derecho. Engrosamiento septal liso y áreas parcheadas de vidrio esmerilado de predominio peribroncovascular. Fractura agudas del aspecto anterior del segundo al séptimo arco costales bilaterales, con cabalgamiento del foco de fractura del cuarto arco costal izquierdo.

IMPRESIÓN:
Tromboembolismo pulmonar subsegmentario de aspecto agudo de una rama apical del LSD. Signos de edema pulmonar agudo asociado a leve derrame pleural bilateral mayor a derecha. Fracturas costales bilaterales.